TC DE TÓRAX

HALLAZGOS:
Tenues opacidades en vidrio esmerilado agrupadas en el segmento posterior del lóbulo superior derecho. Nódulo de 4 mm en el lóbulo inferior derecho sin cambios con respecto a TAC previo. Arbol traqueo bronquial principal permeable. No se observa linfonodos mediastínicos aumentado de tamaño. Las estructuras vasculares mediastínicas no presentan alteraciones. Cámaras cardiacas de tamaño normal.

IMPRESIÓN:
Los hallazgos descritos son compatibles con un cuadro inflamatorio - infeccioso en el lobulo superior derecho. Pequeño nodulo pulmonar de naturaleza indeterminada, estable en tamaño.